Tomografía computada de tórax

Hallazgos:
Árbol tráqueo bronquial principal permeable. Pulmones sin imágenes de condensación. Nódulo pulmonar en la língula superior, de 5 mm (imagen 159). Otro pequeño nódulo posiblemente endobronquial en el segmento anterior del lóbulo superior izquierdo de 3 mm (imagen 91). Ambos nódulos han permanecido estables desde 2015. No se observa otros nódulos pulmonares. Persiste pequeña imagen quística en el segmento basal posterior del lóbulo inferior izquierdo de 9 mm, sin cambios. Superficies pleurales y pericárdicas sin alteraciones. Corazón de tamaño normal. No se observa derrame pericárdico. Grandes vasos mediastínicos de calibre y trayecto normal. Placas de ateroma calcificadas aórticas. No se observa linfonodos mediastínicos aumentados de tamaño. Hernia hiatal paraesofágica con ascenso del fondo gástrico, sin cambios. Leve espondilosis dorsal. Foco de enostosis escapula izquierda. Esqueleto torácico sin lesiones traumáticas ni infiltrativas evidentes. Calcificación mamaria derecha, inespecífica.

Impresión:
Examen sin cambios significativos respecto a estudios previos.